INFORME DE TC DE TÓRAX

HALLAZGOS:
Árbol traqueo-bronquial principal permeable. Atelectasia cicatricial de los segmentos anterior y apical del LSD asociado a bronquiectasias, y sin cambios. No se observan nódulos pulmonares sospechosos. No se observan imágenes de condensación. Bandas atelectásicas bibasales. Superficies pleurales sin alteraciones. Corazón y grandes vasos sin cambios. No se observan linfonodos mediastínicos aumentados de tamaño. Esqueleto torácico sin lesiones traumáticas evidentes. Cambios degenerativos a nivel de columna cervical baja.

IMPRESIÓN:
Examen sin hallazgos sugerentes de diseminación secundaria en el tórax y sin cambios al comparar con estudio anterior.